HALLAZGOS:
Artefacto de movimiento que afecta la visualización de las bases pulmonares. Árbol traqueo-bronquial principal permeable. Pulmones sin imágenes de condensación. Pequeño nódulo pulmonar sólido de 3 mm ubicado en el segmento apical del lóbulo superior derecho (imagen 56). Algunas bandas atelectásicas subsegmentarias bibasales mayores a izquierda. Discreto enfisema pulmonar bilateral predominantemente centrolobulillar más acentuado en los ápices. Derrame pleural laminar izquierdo. Corazón de tamaño aumentado. Pericardio sin alteraciones. Arteria pulmonar aumentada de calibre hasta 42 mm. Dilatación de las arterias pulmonares segmentarias bilaterales. Ateromatosis cálcica coronaria, aórtica y de vasos supraaórticos. No se observan linfonodos mediastínicos aumentados de tamaño. Fracturas costales antiguas bilaterales que comprometen el 4to arco costal anterior y el 9no, 10mo y 11vo arcos costales posteriores a derecha. Y el 4to, 5to, 6to y 7mo arcos costales anteriores izquierdos. Nódulo tiroideo hipodenso izquierdo de 15 x 9 mm. En los segmentos abdominales visibles se identifican quistes renales bilaterales y discretos cambios inflamatorios del tejido perirrenal izquierdo.

IMPRESIÓN:
Algunos signos de hipertensión pulmonar caracterizados por dilatación del tronco pulmonar principal y de sus ramas segmentarias, asociado a cardiomegalia. Fracturas costales bilaterales antiguas. Leve enfisema pulmonar bilateral. Nódulo pulmonar derecho de aspecto indeterminado. Ateromatosis cálcica coronaria, aórtica y de vasos supraaórticos. Nódulo tiroideo izquierdo.